Descripción de hallazgos: Árbol tráqueo bronquial principal permeable. No se observa focos de condensación. Algunas bandas densas lineales en el lóbulo medio y basales izquierdas. Pequeños nódulos pulmonares menores a 3 mm bilaterales. No se observa nódulos sospechosos. Algunas áreas de enfisema centrolobulillar. Leve engrosamiento del intersticio axial bilateral, asociado a discreto engrosamiento septal y a tenue vidrio esmerilado. En el segmento basal posterior del lóbulo inferior derecho se observa un área de retículo y vidrio esmerilado adyacente a osteofitos vertebrales torácicos, compatible con focos de fibrosis peristeofitaria. Linfonodos supraclaviculares, mediastínicos prevasculares, paracardiacos, subaórticos, paratraqueales inferiores derechas, subcarinales y retrocrurales derechos de hasta 10 mm. Aorta ascendente mide 36 mm y el tronco de la arteria pulmonar 27mm. Ateromatosis cálcica aórtica, de tronco supraaórticos y de arterias coronarias. Corazón de tamaño normal. Engrosamiento difuso del pericardio, inespecífico. Calcificaciones en plano valvular mitral. Pequeñas lesiones óseas líticas en los cuerpos vertebrales T10 - T11 y L1, que pueden estar en el contexto de su diagnóstico de referencia. Nódulo tiroideo izquierdo parcialmente calcificado de 8 mm.
Impresión diagnóstica: Linfonodos supraclaviculares y mediastínicos levemente aumentados de tamaño. Tenue patrón intersticial pulmonar bilateral, inespecífico. Mínimo enfisema pulmonar. Nódulo tiroideo izquierdo. Ateromatosis cálcica aórtica, de troncos supraaórticos y arterias coronarias.